TC de tórax
Descripción de hallazgos: Arbol tráqueo bronquial principal permeable. No se observa bronquiectasias ni lesiones tumorales. Escasas áreas de atenuación en vidrio esmerilado en la língula que dado el antecedente de hemoptisis posiblemente correspondan a sangre. Pequeños nódulos sólidos de naturaleza indeterminada en el segmento superior del lóbulo inferior derecho y segmento basal lateral de este lóbulo, los dos de aproximadamente 5 mm. de diámetro. Arteria pulmonar y aorta de trayecto y calibre normales. No se observa defectos de llene sugerentes de trombos en arteria pulmonar. Calcificaciones en arterias coronarias particularmente en arteria descendente proximal. Cámaras cardíacas de tamaño normal.
Impresión: Areas de atenuación en vidrio esmerilado en língula posiblemente sangre aspirada. Pequeños nódulos de naturaleza indeterminada en el lóbulo inferior derecho. Ateromatosis cálcica coronaria.